TC de tórax

Hallazgos:
Examen técnicamente adecuado, con buena opacificación de la arteria pulmonar y sus ramas. No se observan defectos de llene en el árbol arterial pulmonar compatibles con trombos. Tronco de la arteria pulmonar de 25 mm de diámetro. Cámaras cardiacas de tamaño conservado, con relación VD/VI < 1. Aumento de tamaño de prácticamente todas las lesiones sólidas que se controlan y han aparecido múltiples nuevas lesiones sólidas y algunas con centro necrótico en la pared costal a nivel supra y sub escapular, con persistencia de los múltiples cambios inflamatorios en tórax y brazo derecho. Vena subclavia derecha con signos sugerentes de trombosis crónica, sin cambios significativos. La arteria subclavia derecha presenta un trayecto en parte a través de la masa de mayor tamaño. Restantes grandes vasos mediastínicos sin alteraciones significativas. Corazón de tamaño normal. No se observa derrame pericárdico significativo. No se observan linfonodos mediastínicos aumentados de tamaño. Superficies pleurales y pericardio sin alteraciones. Mínimo derrame pleural derecho. Árbol traqueo-bronquial principal permeable. Pulmones sin imágenes de condensación. Persiste el nódulo sólido bien definido en el segmento basal posterior del lóbulo inferior izquierdo de similar tamaño (imagen 234) y ya no se observa el del lóbulo superior izquierdo. No han aparecido nuevos nódulos. Reservorio de quimioterapia infraclavicular derecho, con extremo distal en vena cava superior. Catéter venoso central sublavio izquierdo con extremo distal en vena cava superior. Resto del examen sin nuevos hallazgos de relevancia que consignar.

Impresión:
Examen sin evidencias de tromboembolismo pulmonar. Aumento significativo del número y tamaño de las masas de la pared torácica y axilar derecha, muchas de las cuales presentan centro necrótico. Extensos cambios inflamatorios de la piel y tejido celular subcutáneo adyacente y numerosas adenopatías locales. Nódulo pulmonar basal izquierdo, sin cambios. Mínimo derrame pleural derecho.